HALLAZGOS:
Tráquea y bronquios principales permeables. Los nódulo descritos en examen previo no presentan cambios significativos. No se identifican nuevos nódulos en este presente estudio. No se identifican focos de condensación. No se identifica derrame pleural. Corazón de tamaño normal. Pericardio sin alteraciones. El tronco arteria pulmonar mide 30 mm de diámetro. Resto de grandes vasos mediastínicos de trayecto y calibre conservado. Ateromatosis de la aorta torácica. No se identifican linfonodos mediastínicos aumentados de tamaño. Esqueleto torácico sin lesiones óseas de aspecto agresivo. Pequeña hernia hiatal.

IMPRESIÓN DIAGNÓSTICA:
Nódulos pulmonares de naturaleza indeterminada, estables.